TC de tórax
Hallazgos: Tráquea y bronquios principales permeables. En el parénquima pulmonar han aparecido pequeños nódulos, el mayor de ellos ubicado en el lóbulo superior derecho de 5 mm, adyacente a la arteria pulmonar. No se observan signos de compromiso intersticial. Superficies pleurales normales. Grandes vasos de configuración y calibre conservado. Corazón de tamaño normal. No se observan linfonodos hiliares o mediastínicos aumentados de tamaño. Glándulas suprarrenales normales.
Impresión: Nódulos pulmonares bilaterales compatibles con implantes secundarios.